Informe de TC de tórax

Hallazgos:
Vía aérea principal permeable. Tubo traqueal bien situado, a 38 mm de la carina. Numerosos nódulos pulmonares bilaterales de distintos tamaños, de distribución predominantemente periférica en todos los lóbulos, varios de ellos cavitados y con halo en vidrio esmerilado. Atelectasia prácticamente completa de los lóbulos inferiores, con obstrucción por secreciones de los bronquios segmentarios. Derrame pleural laminar bilateral. No se observa neumotórax. Leve engrosamiento septal liso pulmonar bilateral de predominio superior. Grandes vasos mediastínicos permeables y de calibre conservado. Corazón de tamaño normal, no se observa derrame pericárdico. Sonda enteral avanzada a abdomen. Adenopatía hiliar derecha de 13 mm. Catéter central derecho con extremo distal en vena cava superior. Sin lesiones óseas de carácter agresivo.

Impresión diagnóstica:
Nódulos pulmonares múltiples bilaterales, que por sus características, son muy sugerentes de embolias sépticas. Atelectasia de lóbulos inferiores. Derrame pleural laminar bilateral. adenopatía hiliar derecha. Algunos signos de edema pulmonar.